Tomografía computada de tórax

Hallazgos:
Árbol traqueo bronquial principal permeable. Parénquima pulmonar con patrón reticular y leve vidrio esmerilado, asociado a bronquiectasias por tracción, de predominio periférico y en gradiente apico-basal. Escasa panalización. No se observan focos de condensación ni nódulos mayores a 3 mm. Superficies pleurales sin alteraciones. Tronco de arteria pulmonar mide 31 mm. Demás vasos mediastínicos de calibre normal. Calcificaciones parietales aorticas. Corazón de tamaño normal. Pericardio sin alteraciones. Linfonodos mediastínicos menores a 10 mm. Esqueleto torácico sin alteraciones. Vía biliar prominente.

Impresión:
Enfermedad pulmonar difusa, sin patrón típico de UIP. En el diagnóstico diferencial cabe mencionar una NSIP variedad fibrosa. Leve aumento de calibre del tronco de arteria pulmonar. Ateromatosis cálcica aórtica